Informe de TC de tórax
Hallazgos: Vía aérea principal permeable. No se observa imágenes de condensación. Opacidad nodular alargada subpleural en el segmento lingular inferior de aproximadamente 10 mm. No se observa derrame pleural ni neumotórax. Grandes vasos mediastínicos de trayecto y calibre normal, con algunas placas de ateroma parcialmente calcificadas parietales aórticas. Corazón de tamaño normal. Leve cantidad de líquido pericárdico. Linfonodos mediastínicos de tamaño normal.
Impresión: Opacidad nodular lingular de naturaleza indeterminada, posiblemente linfonodo intrapulmonar. Se sugiere controlar. Ateromatosis cálcica aórtica.